DESCRIPCIÓN DE HALLAZGOS:
Árbol traqueo-bronquial principal permeable. Pulmones adecuadamente insuflados, sin imágenes de condensación. Enfisema pulmonar moderado, de distribución centrolobulillar y predominio en lóbulos superiores. Nódulos pulmonares calcificados de 4 mm (imagen 132) y 2 mm (imagen 166), benignos. Atelectasias lineales en lóbulos inferiores y medio. No se observa derrame pleural. Imagen nodular calcificada de 6 mm (imagen 198) en pared torácica derecha. Corazón de tamaño normal, pericardio sin alteraciones. Calcificación moderada de arterias coronarias, arco aórtico, vasos supraórticos y aorta descendente. Grandes vasos mediastínicos de trayecto y calibre normales. Carótida izquierda emerge desde tronco braquiocefálico. No se observan linfonodos mediastínicos aumentados de tamaño. Esqueleto torácico sin lesiones traumáticas ni infiltrativas evidentes. Sonda enteral con extremo distal en duodeno.

IMPRESIÓN:
Examen sin evidencia de diseminación secundaria. Moderado enfisema. Ateromatosis calcificada coronaria, aórtica y de vasos supraórticos.